TC DE TÓRAX

HALLAZGOS:
Vía aérea principal permeable. No se observa condensaciones. Los nódulos pulmonares de mayor tamaño que se controlan permanecen estables, miden 6 mm en el segmento basal posterior del lóbulo inferior derecho, medial del lóbulo medio y língula, otros más pequeños han disminuido discretamente de tamaño, p.ej. un nódulo del segmento basal lateral del lóbulo inferior izquierdo ha disminuido de 6 a 5 mm. No se observa derrame pleural. Grandes vasos del mediastino permeables y de calibre conservado. Reservorio en hemitórax derecho con extremo distal de catéter en aurícula derecha. Corazón de tamaño normal, no se observa derrame pericárdico. No se observa adenopatías mediastínicas ni hiliares. Esqueleto torácico sin lesiones destructivas.

IMPRESIÓN DIAGNÓSTICA:
Control de nódulos pulmonares bilaterales, con estabilidad de algunos y leve disminución de tamaño de otros. Resto del estudio sin variaciones significativas.